TC de tórax

Hallazgos:
Artefacto de movimiento e hipoinsuflación limitan la evaluación de examen. Tráquea y bronquios principales permeables. No se observan imágenes de condensación ni nódulos mayores de 5 mm. Opacidades en vidrio esmerilado bilaterales de predominio basal que en el contexto del paciente pudiese corresponder a zonas de contusión o fenómeno hipoventilatorio. Atelectasias subsegmentarias bilaterales. Placas pleurales a izquierda. No se observa derrame pleural ni neumotórax. Corazón de tamaño normal. Pericardio sin alteraciones. Ateromatosis coronaria izquierda y aórtica. Grandes vasos mediastínicos de trayecto y calibre normales. No se observan linfonodos mediastínicos aumentados de tamaño. Esqueleto torácico sin lesiones óseas traumáticas ni destructivas evidentes.

Impresión diagnóstica:
Placas pleurales izquierdas, considerar exposición a asbesto. Opacidades en vidrio esmerilado bilaterales, de naturaleza indeterminada. Ateromatosis aórtica y coronaria izquierda.